TC DE TÓRAX

DESCRIPCIÓN DE HALLAZGOS:
Cuerpo, manubrio y apéndice xifoides del esternón sin lesiones traumaticas ni destructivas. Inclinación esternal con lado derecho mas alto, se estimó en 15°; determina incurvacion y prominencia del 4° al 6° cartílagos costales derechos. Espacio retroesternal, sin alteraciones Las uniones esternocostales se observan normales. No se observan lesiones óseas traumáticas, ni destructivas. Árbol tráqueo-bronquial principal permeable. Grandes vasos mediastínicos de trayecto y calibre normal. Pulmones adecuadamente insuflados, sin evidencias de condensación. No se observa derrame pleural. Linfonodos mediastínicos menores a 10 mm. Corazón de tamaño normal. IR: Ti

IMPRESIÓN DIAGNÓSTICA:
Saluda